Hallazgos: Tráquea y bronquios fuentes permeables. Grandes vasos mediastínicos de calibre y trayecto conservado. Pulmones bien insuflados. Se observan imágenes de impactacion mucosa de bronquios subsegmentarios en el lóbulo superior, medio e inferior derecho, asociadas a algunas densidades centrolobulillares en “arbol en brote”. Enfisema centro-lobulillar. No se observan condensaciones. Cámaras cardiacas de tamaño conservado. No se observan linfonodos mediastínicos aumentados de tamaño. En ventana ósea no se observan lesiones.
Impresión diagnóstica: Escasas opacidades centrolobulillares en lóbulo superior y medio derecho posiblemente por bronquiolitis infecciosa. Enfisema centrolobulillar.